Informe de TC de tórax
Hallazgos: Árbol traqueo-bronquial principal permeable. Leve engrosamiento difuso de paredes bronquiales. Pulmones adecuadamente insuflados, con opacidades lineales en el segmento posterior del lóbulo superior derecho de aspecto residual. No identifico imágenes de condensación ni nódulos. Atelectasias lineares en segmento posterior del lóbulo superior derecho, lóbulo medio y língula. Superficies pleurales lisas sin derrame pleural. Grandes vasos mediastínicos sin alteraciones. Aorta ascendente y descendente de calibre conservado, elongada. Calcificaciones parietales aortica y coronarias. Tronco de la arteria pulmonar aumentado de calibre, mide 35mm. Linfonodos mediastínicos de tamaño normal. Corazón de tamaño normal, pericardio sin alteraciones.
Impresión: Control neumonia LSD, con regresión de las opacidades peribronquiales. Ateroesclerosis aortica y coronaria. Dilatación tronco arteria pulmonar.